Tomografía computada de tórax
Hallazgos: Traquea y bronquios principales permeables. Campos pulmonares bien expandidos. No hay condensaciones. No hay signos de enfermedad de vía aérea pequeña. Nódulo pulmonar calcificado en el segmento posterior del lóbulo superior derecho, de 2,7 mm. Nódulo pulmonar de 4 mm en el lóbulo inferior derecho. No se observa derrame pleural. Corazón de tamaño normal. No hay derrame pericardio. Arteria pulmonar de calibre normal, mide 2,7 cm. No se identifican defectos de llene en ramas de arteria pulmonar. Calcificaciones parietales aórticas. No se identifican linfonodos mediastínicos aumentados de tamaño.
Impresión diagnóstica: Nódulo pulmonar de naturaleza indeterminada en lóbulo inferior derecho. Nódulo calcificado en lóbulo superior derecho.de aspecto benigno. Ateromatosis calcica aórtica.